Hallazgos:
Tráquea y bronquios principales permeables y de calibre normal. Pequeño nódulo de 3 mm en el segmento apical del lóbulo superior derecho. Superficies pleurales normales, sin derrame. Grandes vasos de configuración y calibre conservado. Corazón de tamaño normal. No se observan linfonodos hiliares o mediastínicos aumentados de tamaño. Glándulas suprarrenales normales. No se observan lesiones óseas.

Impresión:
Pequeño nódulo pulmonar en el lóbulo superior derecho, de aspecto tomográfico indeterminado. No se observan otros hallazgos.